TC de tórax

Hallazgos:
Árbol tráqueo-bronquial principal permeable. Pulmones adecuadamente insuflados, parénquima de volumen y arquitectura conservados. En el vértice pulmonar izquierdo se observa bullas subpleurales, la de mayor tamaño mide 12 mm. Superficies pleurales y pericardio sin alteraciones. Corazón de tamaño normal. Grandes vasos mediastínicos de trayecto y calibre normales. No se observa linfonodos mediastínicos aumentados de tamaño. Pequeñas imágenes radiolúcidas en vértebras dorsales (especialmente segunda y tercera) y esternón, de aspecto no agresivo.

Impresión:
Bullas subpleurales en vértice izquierdo. Pequeñas imágenes radiolúcidas óseas, eventualmente caracterizar con RM de columna dorsal de acuerdo con valoración clínica.